TOMOGRAFÍA COMPUTADA DE TÓRAX
HALLAZGOS: Examen técnicamente adecuado, con buena opacificación de la arteria pulmonar y sus ramas. No se observan defectos de llene en el árbol arterial pulmonar compatibles con trombos. Tronco de la arteria pulmonar de 24 mm de diámetro. Grandes vasos mediastínicos sin alteraciones. Ateromatosis aórtica. Cámaras cardiacas aumentadas de tamaño conservado, con relación VD/VI < 1. Árbol traqueo-bronquial principal permeable. Focos de relleno alveolar en la periferia de los segmentos basales del lóbulo inferior derecho, asociado a engrosamiento de las ´paredes bronquiales y nódulos centrolobulillares bibasales, con disposición en árbol en brote, de predominio derecho. Bronquiectasias cilíndricas en el lóbulo superior derecho. Superficies pleurales y pericardio sin alteraciones. No se observan linfonodos mediastínicos aumentados de tamaño. Esqueleto torácico sin lesiones traumáticas ni infiltrativas evidentes. Cambios degenerativos de la columna dorsal.
IMPRESIÓN: Examen sin evidencias de tromboembolismo pulmonar. Los hallazgos descritos en el parénquima pulmonar, impresionan en contexto de cuadro inflamatorio-infeccioso en evolución. Enfermedad de la vía aérea con broquiectasias en LSD. Ateromatosis aórtica.